TC de tórax
Hallazgos: Árbol traqueo bronquial principal permeable. Disminución de volumen del lóbulo superior derecho (antecedente de segmentectomía). En este lóbulo y adyacente a la sutura metálica se observa foco de condensación de aspecto masiforme (bordes relativamente bien definidos y ausencia de broncograma aéreo) de aproximadamente 6 cm en el eje mayor. Linfonodos hiliares derechos y mediastínicos paratraqueales ipsilaterales discretamente aumentados de tamaño. Corazón de tamaño normal. Pericardio sin alteraciones. No se observa derrame pleural. Grandes vasos mediastínicos sin alteraciones. Esqueleto torácico sin lesiones infiltrativas ni destructivas evidentes.
Impresión: Cambios post quirúrgicos del lóbulo superior derecho, con foco de condensación adyacente, de aspecto masiforme. Adenopatías hiliares y mediastinicas.